TC de tórax
Descripción de hallazgos: Vía aérea principal permeable. No se observa focos de condensación ni nódulos pulmonares mayores de 4 mm. Pequeño nódulo calcificado paracisural derecho, benigno. No se observa derrame pleural. Superficie pleural lisa. Grandes vasos del mediastino permeables y de calibre normal. Corazón de tamaño normal, sin derrame pericárdico. Linfonodos mediastínicos de tamaño normal. Glándula tiroides heterogénea, con algunos linfonodos peritiroideos levemente aumentados de tamaño. Esqueleto torácico sin lesiones infiltrativas.
Impresión diagnóstica: Sin evidencias de diseminación secundaria.